INFORME DE TC DE TÓRAX
DESCRIPCIÓN DE HALLAZGOS: Determinación de calcio coronario: Las arterias coronarias se originan en sus senos respectivos, de trayecto habitual. La medición del calcio coronario es de 1098 UA, que se ubica en el percentil 97 para la edad del paciente. Calcificaciones en anillo valvular aórtico. Calcificaciones en la región sinusal aórtica y en la aorta descendente. El tronco de la arteria pulmonar de calibre normal, mide 28 mm. Parénquima pulmonar visible sin alteraciones significativas. Esteatosis hepática.
IMPRESIÓN: Ateromatosis coronaria severa, con riesgo de isquemia miocárdica. Valvulopatía degenerativa aórtica.